Tomografía computada de tórax
Hallazgos: Árbol tráqueo-bronquial principal permeable. Grandes vasos mediastínicos de trayecto y calibre normal. Tronco de arteria pulmonar de calibre normal, mide 28 mm. Pulmones bien insuflados, sin imágenes de condensación. Nódulo calcificado de 2mm en el segmento apicoposterior del LSI. No se observa derrame pleural. No se observa linfonodos mediastínicos aumentados de tamaño. Corazón de tamaño normal. Pericardio sin alteraciones. Calcificaciones parietales del arco aortico. Aorta descendente elongada. En abdomen se observan ambos riñones aumentados de tamaño con incontables lesiones quísticas bilaterales. Hígado de tamaño normal, con numerosos quistes en su parénquima, el mayor de hasta 38mm.
Impresión: Signos de enfermedad poliquística hepatorrenal. Ateromatosis calcica aórtica.